Tomografía computada de tórax

Hallazgos:
Árbol traqueo bronquial principal permeables. Pulmones de volumen conservado. No se observan nódulos pulmonares. No se observa focos de condensación. Las estructuras vasculares mediastínicas no presentan alteraciones, salvo algunas placas calcificadas en las paredes aórticas. Cámaras cardíacas de tamaño normal. En la pared torácica izquierda, entre la pared costal y la escápula , se observa una lesión expansiva, con densidad de tejido adiposo, de aproximadamente 8.7 cm de diámetro transverso, 2.5 cm de grosor y 14 cm en el eje craneo caudal, que desplaza el plano muscular (serrato mayor) separándolo de la pared costal. Presenta además una pequeña digitación en el espacio intercostal desplazando la superficie pleural. No se observa lesión ósea.

Impresión:
Tumor de estirpe lipomatoso intermuscular profundo de la pared torácica izquierda.